TC de tórax

Hallazgos:
Vía aérea principal permeable. Algunas secreciones traqueales. Atelectasias cicatriciales en ambos ápices pulmonares y en el segmento superior del lóbulo inferior derecho. con bronquiectasias y bronquiolectasias, nódulos calcificados y retracción pleuroparenquimatosa. Pequeños nódulos centrolobulillares en vidrio esmerilado en el lóbulo inferior derecho, con mayor compromiso del segmento superior, también se observa tenues opacidades peribroncovasculares en vidrio esmerilado en el segmento lateral del lóbulo medio. No se identifica focos de condensación ni nódulos sospechosos. Placas pleurales calcificadas derechas en el aspecto anterior, posterior y diafragmático. Última de 65 mm. No se observa engrosamiento ni calcificaciones pleurales a izquierda. Corazón de tamaño normal. Pericardio sin alteraciones. Ateromatosis coronaria. Grandes vasos mediastínicos de calibre y trayecto habitual. Ateromatosis aórtica. Múltiples linfonodos hiliares y mediastínicos calcificados. Esqueleto torácico sin lesiones agresivas. Espondilosis y osteocondrosis dorsal. Nódulo ovalado con densidad tejido adiposo intramuscular dorsal superior derecho, con una fina cápsula, que mide aproximadamente 2. 5 x 10 cm.

Impresión:
Cambios secuelares pulmonares apicales bilaterales, del lóbulo inferior derecho y placas pleurales calcificadas derechas, probablemente secundarios a infección por TBC. Pequeños nódulos centrolobulillares en lóbulo inferior derecho y focos de vidrio esmerilado del lóbulo medio, que pueden traducir un proceso inflamatorio. Ateromatosis aortocoronaria.